TC de tórax
Hallazgos: Árbol traqueo bronquial principal permeable. Tubo endotraqueal con extremo distal ubicado a 38 mm de la carina. Condensación y atelectasia completa de los lóbulos inferiores y parcial de lóbulo medio y língula, sin cambios significativos respecto a estudio previo. Leve derrame pleural bilateral, mayor a derecha, sin cambios. Pericardio sin alteraciones. Corazón y grandes vasos mediastínicos sin cambios. No se observan linfonodos mediastínicos mayores de 10 mm. Sonda enteral con extremo distal avanzado hacia abdomen. Catéter central izquierdo, con extremo distal en vena subclavia ipsi lateral. Dos catéteres centrales a derecha, uno con extremo distal en vena cava superior y el otro en aurícula derecha. Resto sin cambios significativos.
Impresión: Atelectasia y condensación de lóbulos inferiores y parcial de lóbulo medio y língula, sin cambios. Leve derrame pleural bilateral mayor a derecha, sin cambios significativos.